TOMOGRAFÍA COMPUTADA DE TÓRAX

HALLAZGOS:
La aorta torácica es de calibre normal, mide aproximadamente 2.8 cm. en el segmento ascendente y 2.1 cm. en el segmento descendente, presenta moderados cambios ateromatosos con placas calcificadas y no calcificadas de predominio en el arco y segmento descendente, no hay áreas de estenosis significativa ni placas ulceradas. Troncos supra-aórticos de origen convencional, sin estenosis. Corazón aumentado de tamaño con crecimiento de ambas aurículas. Marcapaso ubicado en pared torácica superior izquierda con extremo a nivel de rama del seno venoso. No observo adenopatías ni hematomas mediastínicos. Hernia hiatal por deslizamiento que contiene gran parte del estómago, mide por lo menos 8 cm., en la región dependiente del estomago hay un área espontáneamente hiperdensa, correspondiente al contenido, que sin embargo no modificó su densidad ni extensión durante las distintas fases del estudio. Arteria pulmonar de calibre normal. Tráquea y bronquios principales permeables. Parénquima pulmonar bien expandido, sin masas ni áreas de consolidación, engrosamiento de los septos interlobulillares en lóbulos superiores sugerentes de edema intersticial.

IMPRESIÓN:
Cambios ateromatosos de la aorta torácica. Contenido espontáneamente hiperdenso que puede ser de naturaleza hemática a nivel del estómago ascendido a hernia hiatal, que no mostró evidencia de sangrado activo durante este examen. Cardiomegalia.